TC de tórax

Hallazgos:
Árbol tráqueo-bronquial principal permeable. Aorta de trayecto y calibre normal, con placas de ateroma calcificadas parietales. Arteria pulmonar mide 30 mm a nivel del tronco principal. Pulmones bien insuflados, sin imágenes de condensación. Nódulos pulmonares izquierdos de igual tamaño que en examen previo. Densidades reticulares asociadas a bronquiectasias y bronquiolectasias por tracción de predominio basal y periférico, con escasa panalizacion, sin cambios respecto a examen anterior. No se observa derrame pleural. Linfonodos mediastinicos menores de 10 mm. Corazón de tamaño normal.

Impresión:
Control nódulos pulmonares izquierdos de cambios respecto a examen previo. Signos de fibrosis pulmonar sin cambios respecto a examen previo. Ateromatosis aortica. Aumento de calibre de arteria pulmonar.